Informe de TC de tórax
Hallazgos: Árbol traqueo-bronquial principal permeable. No se observan sin imágenes de condensación ni nódulos sospechosos. Superficies pleurales y pericardio sin alteraciones. Corazón levemente aumentado de tamaño. Grandes vasos mediastínicos de trayecto y calibre normales. No se observan linfonodos mediastínicos aumentados de tamaño. Esqueleto torácico sin lesiones traumáticas ni infiltrativas evidentes.
Impresión: Examen sin evidencias de diseminación intratorácica. Leve cardiomegalia.